Informe de TC de tórax

Descripción de hallazgos:
Árbol traqueo-bronquial principal permeable. No se observan focos de condensación. Dos nódulos sólidos en el segmento lingular de 7 x 5 mm (imagen 124) y otro de 4 mm (imagen 125), de mayor tamaño que en examen previo. Nódulo sólido de 2 mm en el segmento basal lateral del lóbulo inferior izquierdo (imagen 231), sin cambios. No se observa derrame pleural. Corazón de tamaño normal. Superficie pericárdica sin alteraciones. Grandes vasos mediastínicos de trayecto y calibre conservados. Linfonodo paratraqueal inferior derecho de 10 mm. No se observan lesiones óseas destructivas en el esqueleto torácico. Reservorio de quimioterapia pectoral izquierdo con extremo distal de catéter en vena innominada.

Impresión:
Aumento de tamaño de nódulos pulmonares del lóbulo superior izquierdo.